HALLAZGOS:
Árbol traqueobronquial principal permeable. Pequeños nódulos pulmonares bilaterales, sin cambios respecto a estudio previo. No se observa imágenes de condensación ni han aparecido otros nódulos. Superficies pleurales y pericardio sin alteraciones. Corazón de tamaño normal. Ateromatosis coronaria. Grandes vasos mediastínicos de calibre y trayecto conservado. Calcificaciones parietales aórticas. Reservorio subcutáneo en pared torácica superior derecha, catéter con su extremo distal en aurícula derecha. No se identifican adenopatías mediastínicas. Pequeña hernia hiatal por deslizamiento. Esqueleto óseo torácico sin lesiones de aspecto agresivo.

IMPRESIÓN DIAGNÓSTICA:
Pequeños nódulos pulmonares que han permanecido estables.